Antecedentes clínicos:
Cáncer de colon. Se compara con examen de julio de 2017.

Hallazgos:
Vía aérea principal permeable. No se observa focos de condensación. Cambios postquirúrgicos en el pulmón derecho. El nódulo del lóbulo inferior derecho actualmente corresponde a una masa de 33 mm que oblitera los bronquios subsegmentarios basales posteriores. Se asocia a varios otros nódulos satélites adyacentes de hasta 9 mm. Pequeño nódulo de 2 mm en el segmento apicoposterior del lóbulo superior izquierda, sin cambios. No se observa derrame pleural. Superficie pleural lisa. Grandes vasos mediastínicos permeables y de calibre conservado. Corazón de tamaño normal, no se observa derrame pericárdico. Adenopatías paracardíacas derechas de hasta 9 mm, estables. Linfonodos hiliares derechos de hasta 7 mm, también estables. Nódulo calcificado axilar izquierdo. Reservorio de quimioterapia hemitórax derecho con extremo distal de catéter en vena cava superior. Esqueleto torácico sin lesiones destructivas. Secuela de fractura del séptimo arco costal derecho.

Impresión diagnóstica:
Masa y nódulos pulmonares en el lóbulo inferior derecho de aspecto secundario, de mayor tamaño que en examen previo. Resto sin cambios significativos.